TC de tórax

Hallazgos:
Tráquea y bronquios principales permeables. Pulmones adecuadamente insuflados, no presentan focos de condensación. Pequeños nódulos de de 2 mm en los segmentos basal posterior del lóbulo inferior derecho (imagen 231), anterior del lóbulo superior izquierdo (81) y basal anteromedial del lóbulo inferior izquierdo (216). No se observa linfoadenopatías. Superficies pleurales conservadas, sin derrame. Grandes vasos mediastínicos de calibre y trayecto normal. Esófago dilatado con contenido hidroaéreo, en relación a engrosamiento parietal concéntrico de la unión gastroesofágica, concordante con el antecedente. Esqueleto torácico sin lesiones infiltrativas. Espondilosis multisegmentaria dorsal. Tiroides heterogénea, con pequeños nódulos hipodensos.

Impresión:
Pequeños nódulos pulmonares bilaterales, de naturaleza indeterminada.